HALLAZGOS:
Examen técnicamente adecuado, con buena opacificación de la arteria pulmonar y sus ramas. No se observan defectos de llene en el árbol arterial pulmonar compatibles con trombos. Tronco de la arteria pulmonar de 27 mm de diámetro. Cámaras cardiacas de tamaño conservado, con relación VD/VI < 1. Ateromatosis coronaria. Grandes vasos mediastínicos sin alteraciones. Adenopatías subaórticas y subcarinales de hasta 12 mm de eje mayor, sin cambios. Linfonodos cervicales bajos de hasta 12 mm. Leve derrame pleural izquierdo con densidad líquida, sin signos de loculación. Pericardio sin alteraciones. Árbol traqueo-bronquial principal permeable. Ha aparecido extensas opacidades en vidrio esmerilado difusas bilaterales que compromete todos los segmentos pulmonares, tanto perihiliar como en la periferia, de discreta mayor cuantía en el lóbulo superior derecho, con algunas áreas más condensantes predominantemente en el segmento apical de lóbulo superior derecho, segmento basal posterior del lóbulo inferior derecho. Asociado a engrosamiento septal interlobulillar bilateral, de mayor cuantía. Persisten zonas de destrucción quística del lóbulo inferior izquierdo, de pared engrosada en su aspecto más inferior rodeada de imágenes nodulares, de hasta 17 mm, impresiona de leve mayor tamaño en estudio previo. Lesiones líticas en el 8º y 10º cuerpo vertebral dorsal.

IMPRESIÓN:
Examen sin evidencias de tromboembolismo pulmonar. Extensas opacidades en vidrio esmerilado difusas bilaterales con algunas áreas más condensantes, sugerentes de proceso inflamatorio infeccioso en evolución. Controlar según evolución. Áreas de destrucción quística de pared engrosada del lóbulo inferior izquierdo, con componente nodular vecino, de aspecto neoplásico, de leve mayor tamaño en estudio previo. Leve derrame pleural izquierdo, sin cambios. Lesiones de aspecto metastásico de la columna dorsal, sin cambios.